Tomografía computada de tórax

Descripción de hallazgos:
Examen limitado por artefactos de movimiento lo que limita la evaluación subsegmentaria. Se obtiene una adecuada opacificación de la arteria pulmonar y sus ramas. Tronco de la arteria pulmonar de calibre normal (2,1 cm). Se observan imágenes endoluminales sugerentes de trombos, en la rama arterial subsegmentaria del segmento basal lateral del lóbulo derecho, la que se encuentra levemente dilatada y se asocia a foco de condensación de este segmento. No observo otras imágenes endoluminales sugerentes de trombos. Árbol tráqueo bronquial principal permeable. No se observan adenopatías mediastínicas mayores a 10 mm. Corazón de tamaño normal. No se observa derrame pericárdico. Se observa válvula de derivación ventrículo peritoneal en el plano subcutáneo izquierdo. No se observa derrame pleural.

Impresión:
Tromboembolismo pulmonar a nivel subsegmentario agudo.